Descripción de hallazgos:
Árbol traqueo-bronquial principal permeable, con mínima cantidad secreciones en el bronquio para el lóbulo superior derecho. Pequeños nódulos pulmonares de 3 mm ubicados en el segmento lingular inferior (imagen 244) y segmento basal lateral del lóbulo inferior derecho (imagen 253). Nódulos calcificados de aspecto benigno (imágenes 218 y 251) Atelectasias subsegmentarias lineales en las bases pulmonares. No se observa derrame pleural ni pericárdico. Corazón de tamaño normal. Calcificaciones en DA. Vena yugular interna izquierda disminuida de calibre, lo que puede estar en contexto de trombosis crónica. Grandes vasos mediastínicos de trayecto y calibre conservados. Pequeña hernia hiatal por deslizamiento, y linfonodo periesofágico de 6mm adyacente , inespecífico. No se identifican lesiones infiltrativas ni destructivas evidentes en el esqueleto torácico. Cambios degenerativos de columna dorsolumbar.

Impresión diagnóstica:
Dos pequeños nódulos pulmonares, indeterminados. Ateromatosis de vasos coronarios.